TC DE TÓRAX
HALLAZGOS: Árbol traqueo-bronquial principal permeable. Cambios actínicos pulmonares en lóbulos superiores. Han aparecido nódulos pulmonares bilaterales, de distribución aleatoria, algunos subpleurales, la mayoría sólidos, en número mayor a 20, los mayores de 13 mm subsólido en el segmento apical del lóbulo superior derecho y sólido en el segmento basal posterior del lóbulo inferior izquierdo. No se observa focos de condensación. No se identifica derrame pleural ni pericárdico. Corazón de tamaño normal. Grandes vasos mediastínicos de trayecto y calibre normal. Adenopatías hiliares bilaterales de hasta 10 mm a derecha. No se identifica adenopatías mediastínicas. Lesiones osteoblásticas en cuerpos vertebrales dorsales y lumbares. Compromiso osteolítico del cuerpo vertebral L1 y de los elementos posteriores de L1 y L2. Otra pequeñas imágenes líticas y blásticas en esternón y algunos arcos costales, sin fracturas. Leve disminución de altura del cuerpo vertebral T6 en su plataforma superior. Todas estas lesiones óseas no estaban presentes en estudio previo. Reservorio de catéter en hemitórax superior izquierdo con extremo insinuado en aurícula. Cambios postquirúrgicos de mastectomía derecha.
IMPRESIÓN DIAGNÓSTICA: Hallazgos sugerentes de implantes secundarios de primario conocido caracterizados por nódulos pulmonares, adenopatías hiliares y lesiones óseas.